INFORME DE TC DE TÓRAX

HALLAZGOS:
Árbol traqueo-bronquial principal permeable. Atelectasias subsegmentarias bibasales. No se identifican imágenes de condensación ni nódulos pulmonares mayores de 5 mm de diámetro. No se observa derrame pleural. Pericardio fino. Silueta cardiaca de tamaño normal. Grandes vasos mediastínicos de trayecto conservado. Tronco de arteria pulmonar mide 21 mm. Aorta de calibre normal. Escasas placas calcificadas aórticas y en arterias coronarias. No se observan adenopatías mediastínicas. Esqueleto torácico sin lesiones de aspecto infiltrativo. Espondilosis dorsal. Clips metálicos en lecho vesicular.

IMPRESIÓN:
Atelectasias subsegmentarias basales. Ateromatosis aortocoronaria.